TC DE TÓRAX
DESCRIPCIÓN DE HALLAZGOS: Árbol traqueo-bronquial principal permeable. Laringocele derecho. Se observa pequeña imagen nodular de 3 mm, en aspecto lateral izquierdo de traquea, exofítico, que no se moviliza post-maniobras de expectoración. Pulmones adecuadamente insuflados, sin imágenes de condensación. Pequeñas bandas atelectásicas subsegmentarias de lóbulos superiores. Dos nódulos sólidos calcificados a nivel de ambos lóbulos superiores, menores de 4 mm de aspecto benigno. No se observan imágenes nodulares sospechosas. Superficies pleurales y pericardio sin alteraciones. Corazón de tamaño normal. Grandes vasos mediastínicos de trayecto y calibre normales. No se observan linfonodos mediastínicos aumentados de tamaño. Esqueleto torácico sin lesiones de carácter agresivo.
IMPRESIÓN: Estudio de neoplasia de recto sin evidencias de diseminación. Nódulo de la pared traqueal de naturaleza indeterminada.